TC de tórax

Descripción de hallazgos:
Adecuada opacificación de la aorta toráxica, sin evidenciar en ella dilataciones aneurismáticas ni flap de disección.No se evidencia placas de ateroma significativas ni zonas de estenosis.Troncos supraaórticos con diámetro y permeabilidad conservados. No se observan defectos de llene en el árbol arterial pulmonar compatibles con trombos. Tronco de la arteria pulmonar de 27 mm de diámetro. Cámaras cardiacas de tamaño conservado, con relación VD/VI < 1. Grandes vasos mediastínicos de disposición normal.. No se observan linfonodos mediastínicos aumentados de tamaño. Superficies pleurales y pericardio sin alteraciones. Árbol traqueo-bronquial principal permeable. Pulmones adecuadamente insuflados, sin imágenes de condensación. Nódulo calciicado de 3 mm de el segmento basal posterior izquierdo.

Impresión diagnóstica:
Examen sin evidencias de sindrome aórtico agudo. Nódulo pulmonar basal izquierdo, de aspecto benigno.